TOMOGRAFÍA COMPUTADA DE TÓRAX
HALLAZGOS: Examen técnicamente adecuado, con buena opacificación de la arteria pulmonar y sus ramas. Defecto de llene central en rama arterial para el segmento superior del lóbulo inferior derecho, compatible con trombo aspecto agudo, sin imágenes que sugieran infarto pulmonar. El tronco de la arteria pulmonar mide 30 mm de diámetro. Corazón globalmente aumentado de tamaño, con relación VD/VI < 1. No se observa derrame pericárdico. Dilatación de la aorta ascendente de hasta 40 mm con placas de ateromas calcificadas en el arco aórtico, aorta descendente y en el origen de los vasos supraaórticos. El resto de los grandes vasos mediastínicos de calibre y trayecto conservados. No se observan linfonodos mediastínicos aumentados de tamaño. Superficies pleurales y pericárdica sin alteraciones. Árbol traqueo-bronquial principal permeable, con algunos tapones mucosos hacia el lóbulo superior izquierdo. Opacidad de relleno alveolar en el LII el cual se encuentra disminuido de voluemen. Atelectasias subsegmentarias en ambos lóbulos inferiores, língula y lóbulo medio. Esqueleto torácico sin lesiones traumáticas ni infiltrativas evidentes, con cambios degenerativos e incurvación escoliótica de convexidad derecha.
IMPRESIÓN DIAGNÓSTICA: Trombo de aspecto agudo de ramas arteriales para el lóbulo inferior derecho, sin signos de sobrecarga ventricular. Cardiomegalia global. Dilatación de la raíz aórtica asociada ateromatosis cálcica del arco aórtico y aorta descendente. Opacidad de relleno alveolar en el LII que puede corresponder a un foco de condensación asociado a atelectasia parcial del LII.